TC de tórax

Hallazgos:
Árbol tráqueo-bronquial principal permeable. Tubo traqueal a 24 mm de la carina. Focos de condensación en lóbulo superior derecho. Derrame pleural bilateral moderado, algo mayor a derecha, asociados a atelectasias y condensación en los lóbulos inferiores. Aorta torácica de trayecto y calibre normal. Tronco de la arteria pulmonar de calibre aumentado, mide hasta 31 mm. Linfonodos paratraqueales aumentados de tamaño. Corazón aumentado de tamaño. Catéter venoso con extremo distal en vena cava superior. Sonda enteral avanzada a abdomen.

Impresión diagnóstica:
Foco de condensación en el lóbulo superior derecho sugerente de neumonía. Derrame pleural moderado bilateral asociado a condensación y atelectasia en los lóbulos inferiores. Cardiomegalia. Tronco de la arteria pulmonar levemente aumentada de calibre aumentado.